HALLAZGOS: Traquea y bronquios principales permeables. No se observa linfonodos mediastínicos aumentados de tamaño. Campos pulmonares bien expandidos No se observa nódulos pulmonares No se observa derrame pleural. Corazón de tamaño normal. No hay derrame pericardico.
IMPRESIÓN DIAGNÓSTICA: Examen negativo para diseminación intratorácica.